Informe de TC de tórax
Hallazgos: Árbol traqueo-bronquial principal permeable. Pulmones sin imágenes de condensación. Nódulo alargado de 4 mm en el segmento basal anterior del LID (imagen 101). Nódulo de base pleural de 2 mm en el segmento basal lateral del LID (imagen 118). Nódulo de base pleural de 2 mm en el segmento basal lateral del LII (imagen 116). Banda atelectásica en el segmento anteromedial del LII. Superficies pleurales y pericardio sin alteraciones. Corazón de tamaño normal. Como variante anatómica se observa un arco aórtico a derecha, con subclavia izquierda aberrante retroesofágica. No se observan linfonodos mediastínicos aumentados de tamaño. Acentuada hiperplasia del timo, observándose una área tumefacta hipodensa en su espesor aproximadamente 13 mm. Esqueleto torácico sin lesiones traumáticas ni infiltrativas evidentes.
Impresión diagnóstica: Hiperplasia del timo, con un foco nodular en su espesor sospechoso de timoma. Arco aórtico a derecha, variante anatómica. Nódulos con aspecto de linfonodos intrapulmonares.